Tomografía computada de tórax
Hallazgos: Tráquea y bronquios principales permeables. En el lóbulo medio persiste un pequeño nódulo de 3 mm, sin variaciones al comparar con estudio previo de Abril del 2010. No se observan otros nódulos, focos de condensación ni signos de enfermedad intersticial. Grandes vasos de configuración y calibre normal. Corazón de tamaño normal. No se observan linfonodos hiliares o mediastínicos aumentados de tamaño. Superficies pleurales normales. No se observan adenopatías axilares ni en las regiones cervicales inferiores visibles. Tiroides de tamaño normal.
Impresión: Pequeño nódulo pulmonar en lóbulo medio, sin cambios al comparar con estudio previo.